Hallazgos: Árbol traqueo-bronquial principal permeable. Algunas bronquiectasias cilíndricas en el segmento anterior del lóbulo superior derecho, lóbulo medio, língula y lóbulos inferiores. Impactaciones mucosas pequeñas en la vía aérea distal, especialmente a derecha. No se observa focos de condensación. Áreas parcheadas de diferente atenuación del parénquima pulmonar, constituyendo un patrón en mosaico, de predominio basal, con menor densidad, estructuras vasculares en las áreas hipodensas y que se acentúan en la espiración, especialmente a derecha, compatible con atrapamiento aéreo. Atelectasias subsegmentarias bibasales. Nódulo subsólido mixto de 11 mm en el segmento basal lateral del LID (imagen 267), con componente sólido de 7 mm. Otro pequeño nódulo vidrio esmerilado de 4 mm en segmento (221) Superficies pleurales y pericardio sin alteraciones. Corazón de tamaño normal. Ateromatosis aorto-coronaria. Grandes vasos mediastínicos de calibre normal. No se observa linfonodos mayores de 10 mm, algunos linfonodos mediastínicos e hiliares están calcificados. Espondilosis dorsal multisegmentaria. Calcificaciones mamarias bilaterales.
Impresión diagnóstica: Bronquiectasias bilaterales y signos de bronquiolitis constrictiva, mayor a derecha. Nódulo subsólido en el segmento basal posterior del LID, se sugiere controlar en tres a seis meses. Ateromatosis aorto-coronaria.